TC de tórax

Hallazgos:
Vía aérea principal permeable. Derrame pleural izquierdo moderado, con densidad de agua y sin signos de loculación. Atelectasia parcial del lóbulo inferior izquierdo y atelectasias periféricas en el lóbulo inferior derecho. No se observa nódulos sospechosos. Leve enfisema paraseptal. Grandes vasos mediastínicos permeables de calibre normal. Corazón de tamaño normal. Calcificaciones coronarias. No se observa derrame pericárdico. Glándula tiroides aumentada de tamaño en forma difusa. Linfonodos mediastínicos de tamaño normal. Sin lesiones óseas de carácter agresivo.

Impresión diagnóstica:
Derrame pleural izquierdo moderado. Ateromatosis coronaria. Bocio difuso. Hernia hiatal. Enfisema pulmonar.